Informe de TC de tórax
Hallazgos: Árbol tráqueo-bronquial principal permeable. No observo focos de condensación. Nódulo sólido de 5 mm en el segmento basal posterior del lóbulo inferior derecho (imagen 168). Nódulo subpleural de lóbulo inferior derecho, de 4 mm (imagen 152), con características de linfonodo típico. Tenues opacidades centrolobulillares en vidrio esmerilado en lóbulos superiores. Superficies pleurales y pericardio sin alteraciones. Corazón de tamaño normal. Grandes vasos mediastínicos de calibre y trayecto normal. Tronco de la arteria pulmonar mide 20 mm. No observo linfonodos mediastínicos mayores a 10 mm. Esqueleto torácico sin lesiones traumáticas ni destructivas.
Impresión: Bronquiolitis respiratoria, entidad vinculada al hábito tabáquico. Nódulo pulmonar de naturaleza indeterminada, se sugiere controlar.